TC de tórax

Hallazgos:
Traquea y bronquios principales permeables y de calibre normal No se observan nódulos pulmonares. Leve enfisema pulmonar en las regiones superiores. Derrame pleural bilateral mayor a derecha asociado a condensación adyacente y atelectasia que compromete lo lóbulos inferiores. No se observan signos de loculación. Ateromatosis aortica Arteria pulmonar de calibre normal. Corazón de tamaño normal. Leve derrame pericárdico Linfonodos mediastínicos levemente aumentados de tamaño. Moderado enfisema subcutáneo izquierdo Suturas de esternotomía continuas. Escasa cantidad de gas en herida operatoria y retroesternal. No se observan colecciones.

Impresión:
Transplante cardiaco. Leve derrame pericárdico. Derrame pleural bilateral mayor a derecha asociado a condensación y atelectasia. Enfisema subcutáneo. Cambios postquirúrgicos en pared torácica. No hay evidencia de colecciones.